HALLAZGOS: Examen técnicamente adecuado, con buena opacificación de la arteria pulmonar y sus ramas. No se observan defectos de llene en el árbol arterial pulmonar compatibles con trombos. Tronco de la arteria pulmonar de 24 mm de diámetro. Relación VD/VI < 1. Ambos valores en rango normal. Grandes vasos mediastínicos sin alteraciones. No se observan linfonodos mediastínicos aumentados de tamaño. Corazón de tamaño normal. Superficies pleurales y pericardio sin alteraciones. Árbol traqueo-bronquial principal permeable. Pulmones adecuadamente insuflados, con bandas atelectásicas lineales bilaterales. Se identifica un nódulo redondeado, en vidrio esmerilado, en el segmento lingular superior del LSI, que mide 5 mm. Además se visualiza un nódulo calcificado, de 7 mm, en el segmento apical del LSD. A nivel cervical se observa probable aumento de tamaño de la glándula tiroides, el istmo que mide aproximadamente 11 mm, identificándose un área de menor captación del medio de contraste en el aspecto posterior del lóbulo tiroideo derecho, que mide 8 mm. Esqueleto torácico sin lesiones.
IMPRESIÓN DIAGNÓSTICA: Examen sin signos de tromboembolismo pulmonar. Nódulo pulmonar izquierdo en vidrio esmerilado, que se sugiere controlar en 6 meses. Nódulo pulmonar derecho calcificado, de probablemente benigno. Atelectasias basales bilaterales. Probable aumento del tamaño tiroideo asociado a probable lesión focal del lóbulo tiroideo izquierdo. Se sugiere estudio dirigido con ecografía.